Informe de TC de tórax

Hallazgos:
Se logra adecuado contraste a nivel de arteria pulmonar y ramas segmentarias. Defectos de llene endoluminal periféricos compatibles con trombos agudos, que comprometen a derecha la arteria interlobar, la arteria para el LSD y para el LII, y ramas segmentarias, incluyendo hacia el lóbulo medio. A izquierda existen trombos en la arteria para el LSI, para el LII y múltiples ramas segmentarias de ambos lóbulos. Arteria pulmonar a nivel de la bifurcación de calibre aumentado, mide 33 mm. Cámaras cardiacas de tamaño normal, sin desviación de septo y con relación VD/VI menor a 1. Árbol tráqueo-bronquial principal permeable. Grandes vasos mediastínicos de trayecto y calibre normal. Pulmones sin imágenes de condensación ni nódulos mayores a 3 mm. No se observa derrame pleural. No se observa linfonodos mediastínicos aumentados de tamaño.

Impresión:
Tromboembolismo pulmonar bilateral multisegmentario, sin evidencias de sobrecarga ventricular derecha. Aumento del calibre de la arteria pulmonar, hallazgo que puede estar en el contexto de hipertensión pulmonar.